Hallazgos:
Árbol traqueo-bronquial principal permeable. Bandas atelectásicas bibasales. Engrosamiento del intersticio periférico, y, en menor medida, del axial, bilateral, mayor a derecha asociado a algunas áreas de vidrio esmerilado. No se observa nódulos mayores de 4 mm. Leve derrame pleural bilateral. Pericardio sin alteraciones. Corazón de tamaño normal. Algunas placas calcificadas coronarias. Grandes vasos mediastínicos de trayecto y calibre normales. Ateromatosis aortica calcificada No se observan linfonodos mediastínicos aumentados de tamaño. Várices periesofágicas. Esqueleto torácico sin lesiones traumáticas ni infiltrativas evidentes. Nódulos hipodensos tiroideos de hasta 14 mm en lóbulo derecho.

Impresión:
Signos de edema pulmonar. Leve derrame pleural bilateral. Ateromatosis calcificada aortica y coronaria. Nódulos tiroideos.